TC de tórax
Hallazgos: Tráquea y árbol bronquial izquierdo permeable. Neumonectomía derecha. Toracoplastía derecha. Espacio posteneumonectomía laminar, con contenido liquido, sin contenido aéreo. Adyacente al muñón del bronquio fuente derecho y al esófago se observa una imagen redondeada de 3,7 cm de diámetro, con pared bien definida, calcificada, de contenido hipodenso. Grandes vasos mediastínicos de trayecto y calibre normal. Parénquima pulmonar izquierdo sin focos de condensación ni nódulos. Bandas atelectásicas basales izquierdas. No se observa derrame pleural. No se observa linfonodos mediastínicos aumentados de tamaño. Corazón de tamaño normal.
Impresión diagnóstica: Examen sin evidencias de fístula broncopleural. Colección mediastínica derecha de paredes calcificadas. Neumonectomía y toracoplastía derechas.